Informe de TC de tórax

Descripción de hallazgos:
Vía aérea principal permeable. Cambios postquirúrgicos de lobectomía media. No se observa imágenes de condensación. Persiste nódulo sólido de 8 mm (medía 7 mm) en el segmento basal posterior del lóbulo inferior derecho (imagen 182), homogéneo, de contorno bien definido, sin cambios significativos. No se observa derrame pleural. Corazón de tamaño normal. No se identifica derrame pericárdico. Grandes vasos mediastínicos de calibre normal. No se observan linfonodos aumentados de tamaño. No se identifica lesiones óseas traumáticas ni destructivas. Focos escleróticos en cuerpo esternal, de aspecto no agresivo. Reservorio de quimioterapia en región pectoral derecha, con extremo distal de su catéter en vena cava superior. Hígado con disminución difusa de su densidad compatible con esteatosis e imagen nodular isodensa de 15 mm en el segmento VIII, sin cambios.

Impresión diagnóstica:
Nódulo pulmonar en el LID de discreto mayor tamaño.